TC DE TÓRAX

HALLAZGOS:
Arbol traqueobronquial principal permeable. Grandes vasos mediastínicos de calibre y trayecto normal. Enfisema paraseptal bilateral sin cambios. Patrón de opacidades reticulares, con panalización, bronquiolectasias y bronquiectasias por tracción, de predominio basal y subpleural, similar a examen previo. Nódulos pulmonares sólidos de 4.7 mm en segmento anterior de LSD (imagen 60) y de 5 mm en segmento basal lateral de LII (imagen 109), sin cambios. No se observan otros nódulos pulmonares sospechosos Adenopatías mediastínicas sub-aórticas, paraesofágicas e hilares derechas de hasta 13 mm. Adenopatías axilares izquierdas de hasta 10 mm. Corazón de tamaño normal. Calcificaciones en coronaria izquierda. Calcificaciones parietales de la aorta toráxica, del tronco arterial braquiocefálico y arteria subclavia izquierda No se observan lesiones toráxicas óseas destructivas.

IMPRESIÓN:
Enfermedad pulmonar intersticial fibrótica, con patrón de UIP; sin cambios significativos. Enfisema pulmonar sin cambios Opacidades nodulares pulmonares sin cambios. Ateromatosis de aorta, arterias coronarias y arterias del arco aórtico.